Informe de TC de tórax

Hallazgos:
Tráquea y bronquios de calibre normal, permeables. No se identifican lesiones nodulares pulmonares de aspecto sospechoso ni focos de condensación. Pequeñas opacidades nodulares de morfología poligonal en lóbulo inferior izquierdo, con aspecto de linfonodos intrapulmonares. Superficies pleurales sin alteraciones. Corazón de tamaño normal. Pericardio fino, sin derrame. Grandes vasos mediastínicos de calibre y trayecto normales. Tronco de la arteria pulmonar de 28 mm. No se identifican adenopatías en el mediastino. Esqueleto torácico sin lesiones agresivas evidentes.

Impresión diagnóstica:
Examen sin hallazgos patológicos significativos.